Informe de TC de tórax
Hallazgos: Aorta ascendente sin alteraciones. A nivel de aorta descendente, inmediatamente distal a la emergencia de la arteria subclavia izquierdas se identifica una prótesis endovascular aórtica que mide 40 mm de longitud, sin signos de trombosis ni endoleak. Algunas intercostales levemente dilatadas. El calibre del tronco de la arteria pulmonar alcanza 2,6 cm. La relación entre el diámetro del ventrículo derecho y el ventrículo izquierdo es menor a 1. Engrosamiento de la pared del ventrículo izquierdo que mide 16 mm de diámetro a nivel del septo, compatible con hipertrofia ventricular, sin cambios. No se observa derrame pericárdico. No se identifica derrame pleural. A nivel del parénquima pulmonar no observo focos de condensación. Pequeño nódulo de 5 mm de diámetro a nivel de segmento superior del lóbulo inferior izquierdo. No se observa linfonodos mediastínicos mayores de 10 mm de diámetro.
Impresión diagnóstica: Prótesis endovascular en aorta descendente, sin evidencias de complicación. Hipertrofia ventricular izquierda, sin cambios. Pequeño nódulo pulmonar izquierdo, inespecífico que se sugiere controlar según antecedentes.